TC DE TÓRAX

HALLAZGOS:
Árbol traqueo-bronquial principal permeable. No se identifican nódulos pulmonares sospechosos ni focos de condensación. Atelectasia segmentaria basal posterior del lóbulo inferior izquierdo, con ascenso del hemidiafragma ipsilateral. Atelectasia subsegmentaria lingular inferior Superficies pleurales y pericardio sin alteraciones. Adenopatía paratraqueal derecha ha disminuido significativamente de tamaño, mide 5 mm (previo 8). Conglomerado adenopático paraaórtico actualmente mide 22 en el eje anteroposterior x 7 mm en el eje transverso (previo de 24 x 10). No se identifican otras adenopatías mediastínicas ni hiliares. No se observa linfonodos cervicales ni supraclaviculares aumentados de tamaño. Esqueleto torácico sin evidencia de lesiones traumáticas ni destructivas.

IMPRESIÓN:
Control de adenopatías mediastínicas e hiliares derechas; de menor tamaño que en estudio previo. Atelectasia segmentaria basal posterior del lóbulo inferior izquierdo